Informe de TC de tórax
Hallazgos: Árbol traqueo-bronquial principal permeable. Múltiples nódulos sólidos pulmonares bilaterales, más de 20 nódulos. Los 2 más grandes de 12 mm en la língula y de 10 mm en el segmento apical del lóbulo inferior derecho. Opacidad pleuroparenquimatosa en el segmento apical del lóbulo superior derecho. Leve irregularidad pleural basal derecha, con una calcificación, asociada a disminución de volumen e incurvación de los vasos del lóbulo inferior, posiblemente secuelar. Superficies pleurales y pericardio sin alteraciones. Corazón de tamaño normal. Grandes vasos mediastínicos de trayecto y calibre normales. Ateromatosis aortica y coronaria. Múltiples adenopatías mediastinicas paraaórticas, sub-aorticas, subcarinales, prevasculares, paratraqueales inferiores derechos e izquierdos y hiliar izquierda. En el esqueleto óseo se visualizan lesiones escleróticas en cuerpo vertebral de T4, T6 yT10. Secuelas de tórax de arcos costales posteriores derechos.
Impresión: Múltiples nódulos pulmonares bilaterales y lesiones escleróticas de cuerpos vertebrales dorsales, compatibles con metástasis de primario conocido. Múltiples adenopatías mediastinicas. Ateromatosis aortocoronaria.